INFORME DE TC DE TÓRAX
DESCRIPCIÓN DE HALLAZGOS: Vía aérea principal permeable. Tubo traqueal a 40 mm de la carina. Bronquiectasias cilíndricas en el lóbulo inferior izquierdo. Moderado neumotórax derecho, impresiona mayor que en radiografía del mismo día, sin desplazamiento significativo de las estructuras de la línea media. No se observa focos de condensación. Atelectasia de gran parte del lóbulo inferior derecho. Bandas atelectásicas basales izquierdas. No se observa derrame pleural. Grandes vasos mediastínicos permeables y de calibre conservado. Extensas placas de ateroma parcialmente calcificadas aórticas y en el origen de los troncos supraaórticos. Corazón de tamaño normal. Calcificaciones del anillo mitral y en el plano valvular aórtico. Severas calcificaciones coronarias. No se observa adenopatías mediastínicas. Leve aumento de densidad del tejido adiposo cervical inferior y del mediastino superior adyacente a las venas yugular interna derecha y braquiocefálica derecha. No se observa adenopatías mediastínicas. Sonda enteral avanzada a abdomen. Catéter yugular derecho con extremo distal en vena cava superior. No se observa lesiones óseas de aspecto agresivo. Secuelas de fracturas costales bilaterales.
IMPRESIÓN: Moderado neumotórax derecho. Atelectasia del lóbulo inferior derecho. Extensa ateromatosis aortocoronaria. Bronquiectasias del lóbulo inferior izquierdo.